Informe de TC de tórax
Descripción de hallazgos: Aorta torácica presenta engrosamiento parietal, que capta contraste a nivel techo del cayado aórtico, que se extiende hacia el tronco braquiocefálico derecho y carótida común izquierda, leve engrosamiento de similares características comprometiendo el segmento descendente torácico. Disminución difusa del calibre de la aorta descendente. Algunas calcificaciones finas en segmento tubular ascendente y aorta descendente. No se observan flaps de disección ni dilataciones aneurismáticas. Segmento Medida (mm) Porción sinusal 28 Unión sino-tubular 23 Aorta ascendente 23 Istmo 16 Aorta descendente pre by-pass 16 Aorta descendente post by-pass 11 Oclusión de la arteria subclavia izquierda en su origen, repermeabilizándose mediante flujo reverso desde arterias vertebral y supraescapular. La arteria subclavia derecha que es filiforme. Arteria vertebral derecha de calibre normal. Asimetría de la mamarias internas, mamaria interna derecha de mayor tamaño, generando colaterales hacia arteria epigástrica. La pared de ambas carótidas comunes aparece levemente engrosado, con pequeñas dilataciones focales. Presencia de by-pass aorto-femoral izquierdo con anastomosis a nivel de la unión de T8-T9, permeable. Tronco de la arteria pulmonar de 25 mm de diámetro. Corazón de tamaño normal. No se observa derrame pericardico. No se observan linfonodos mediastínicos aumentados de tamaño. Clips quirúrgicos supraclaviculares izquierdos. Árbol traqueo-bronquial principal permeable. Parénquima pulmonar sin imágenes de condensación. Pequeño nódulo de 3 mm en el segmento basal posterior de LID (imagen 136). Algunas bandas atelectásicas subsegmentarias bibasales. No se observa derrame pleural. Cambios postquirúrgicos de la pared torácica izquierda.
Impresión: Control de arteritis de Takayasu, engrosamiento de aspecto inflamatorio del arco aórtico y origen de carótida izquierda. Oclusión proximal de la arteria subclavia izquierda. estenosis filiforme subclavia derecha. By-pass aorto-femoral izquierdo permeable Pequeño nódulo pulmonar de naturaleza indeterminada.